Informe de TC de tórax
Hallazgos: Árbol traqueobronquial principal permeable. Algunas secreciones mucosas en el tercio superior traqueal. Signos de segmentectomía apical en lóbulo superior derecho. Nódulo en vidrio esmerilado lingular (imagen 149) con pequeñas imágenes cistoídeas en su interior y leve retracción de la cisura mayor y nódulo subsólido con componente cistoídeo en el segmento anterior del lóbulo superior izquierdo (imagen 72) de 14 mm, estables en tamaño. Nódulo subsólido en el segmento apicoposterior del lóbulo superior izquierdo (imagen 58) de 5 mm y otro de 6 mm en el segmento superior del lóbulo inferior izquierdo (imagen 71), no han presentado variaciones en tamaño o morfología. Otros pequeños nódulos calcificados derechos, benignos, no han presentado variación (imagen 113, 124, 171). Calcificaciones ramificadas en la base pulmonar derecha. Banda atelectásica basal izquierda. Sin derrame pleural. Grandes vasos mediastínicos de calibre conservado. Ateromatosis calcificada aórtica y coronaria. Corazón de tamaño normal, sin derrame pericárdico. No han aparecido adenopatías mediastínicas. Esqueleto óseo sin lesiones de aspecto agresivo. Quistes renales derechos de 52 y 16 mm. El hígado con aumento de tamaño del lóbulo izquierdo.
Impresión diagnóstica: Nódulos pulmonares subsólidos bilaterales, sin variaciones en tamaño y morfología. Resto del estudio sin cambios.